Informe de TC de tórax

Antecedentes clínicos de hernia incisional, control absceso hepático. Úlcera aórtica. No se cuenta con exámenes previos. Hallazgos. Tráquea y bronquios de calibre normal, permeables. Leve engrosamiento difuso de paredes bronquiales. No se identifica lesiones nodulares pulmonares sospechosas ni áreas de condensación. Leve enfisema pulmonar paraseptal. No hay evidencias de derrame pleural. Corazón de tamaño aumentado, con dilatación ventricular izquierda, mide 58 mm. Calcificación en arterias coronarias. Arteria pulmonar de calibre normal. Raíz aórtica, aorta ascendente y cayado aórtico de calibre normal, con placas de ateroma parcialmente calcificadas en las paredes. Dilatación sacular de la aorta descendente torácica, con un diámetro máximo de 39 mm, medido a nivel de la vena pulmonar superior izquierda, en una longitud craneocaudal de aproximadamente 7 cm y con una profundidad de aproximadamente 15 mm, en relación a placas ateromatosas de la pared predominantemente hipodensas. No se observa extravasación del medio de contraste ni cambios de la densidad del tejido adiposo circundante. No se identifica adenopatías en mediastino. No se observa lesiones óseas destructivas.

Impresión:
Ateromatosis aortocoronaria, con aneurisma sacular de la aorta descendente, según lo descrito, posiblemente secundario a ulcera penetrante aterosclerótica previa. Dilatación ventricular izquierda. Leve enfisema pulmonar.